Tomografía computada de tórax

Hallazgos:
Árbol tráqueo-bronquial principal permeable. Grandes vasos mediastínicos de trayecto conservado. Tronco de arteria pulmonar de 19mm, aorta ascendente de diámetro 21mm y descendente de 18mm. Pulmones bien insuflados, sin imágenes de condensación. Nódulos múltiples de entre 1 y 5mm en ambos campos, agrupados en LID, el nodulo de mayor tamaño en LID mide 5 mm. No se observa derrame pleural. Adenopatías prevasculares, aortopulmonares, paratraqueles superiores e inferiores e hiliares bilaterales. Corazón de tamaño normal. Derrame pericardico laminar.

Impresión:
Adenopatías mediastínicas e hiliares bilaterales asociado a nódulos múltiples parenquimatosos, plantea sarcoidosis como primera posibilidad.